Tomografía computada de tórax

Hallazgos:
Árbol traqueo-bronquial principal permeable. Engrosamiento difuso de las paredes bronquiales. Ha aparecido foco de condensación periférico en el lóbulo inferior izquierdo, comprometiendo todos sus segmentos. Además han aparecido focos de condensación periféricos en el LID y una pequeña condensación peribroncovascular en el LM. Persisten pequeños focos de condensación periféricos apicales derechos. Opacidades en vidrio esmerilado parcheado peribroncovasculares y periféricas, de mayor extensión. Enfisema paraseptal sustancial y centrilobular confluente, sin cambios. Disminución del leve derrame pleural derecho, sin burbujas de gas en su interior, aún con realce pleural difuso. Derrame pleural laminar a izquierda. Corazón y grandes vasos mediastínicos sin cambios. Catéter venoso yugular derecho con extremo distal en vena cava superior. Adenopatías hiliar derecha de 16 mm, subcarinales y paraórticas, de mayor tamaño. Mínimo neumomediastino anterior. Esqueleto torácico sin lesiones de aspecto agresivo.

Impresión:
Neumonía multifocal, con nuevas condensaciones bilaterales y aumento del vidrio esmerilado. Leve derrame pleural derecho, de menor cuantía. Adenopatías hiliar derecha y mediastínicas, de leve mayor tamaño. Resto del estudio sin cambios significativos que consignar.